Informe de TC de tórax

Hallazgos:
Tráquea y bronquios principales permeables. En el parénquima pulmonar no se observan nódulos ni focos de condensación. En la cisura mayor derecha se observa un pequeño nódulo de 7 mm y otros nódulos adyacentes no mayores de 2 mm que también se encuentran en el plano de la cisura. Grandes vasos de configuración y calibre conservado. En el mediastino se observan adenopatías paratraqueales, en la ventana aortopulmonar y subcarinal. En ambos hilios pulmonares también se observan adenopatías. La adenopatía de mayor tamaño se encuentra en la región subcarinal y mide 4 x 1,6 cm. Luego de la inyección de contraste endovenoso las adenopatías visibles presentan aspecto homogéneo. Corazón de tamaño normal. No se observa derrame pericárdico ni pleural.

Impresión:
Adenopatías mediastínicas e hiliares bilaterales simétricas compatibles con sarcoidosis.